TC de tórax
Hallazgos: La masa pulmonar superior derecha ha aumentado de tamaño. Mide 11 x 5 cm. de diámetro y presenta algunas áreas de menor densidad en su espesor que pueden corresponder a necrosis. No se observan áreas de cavitación. Esta masa contacta ampliamente con la superficie pleural pero no presenta signos de invasión evidente de la pared. En la región inferior del hemitórax se ha agregado un leve derrame pleural con engrosamiento de la pleura asociado y calcificaciones de esta, con mínimo neumotórax a este nivel, lo que sugiere una pleurodesis previa. Persisten los nódulos pleurales visibles en examen anterior, que también han aumentado de tamaño, en especial uno que se ubica en la región inferior adyacente a la vena ácigo y medía 1.2 y actualmente mide 2.4 cm El compromiso intersticial y enfisema pulmonar descrito previamente no presenta variaciones. No se observa linfonodos hiliares o mediastínicos aumentados de tamaño. Grandes vasos de calibre y configuración normal.
Impresión: Control de neoplasia pulmonar derecha, con aumento de tamaño de la lesión primaria y lesiones secundarias pleurales visibles previamente. Leve derrame pleural derecho asociado a calcificaciones pleurales.